Informe de TC de tórax
Descripción de hallazgos: Examen técnicamente adecuado, con buena opacificación de la arteria pulmonar y sus ramas, pero con artefacto de movimiento. Se aprecia reflujo del medio de contraste hacia la vena cava inferior y hepaticas, lo que puede estar en el contexto de insuficiencia cardiaca. No se observan defectos de llene en el árbol arterial pulmonar compatibles con trombos. Tronco de la arteria pulmonar de 29 mm de diámetro. Cámaras cardiacas aumentadas de tamaño, pero con relación VD/VI < 1. Aorta elongada con calcificaciones periteales. No se observan linfonodos mediastínicos aumentados de tamaño. Pericardio sin alteraciones. Árbol traqueo-bronquial principal permeable. Pulmones parcialmente insuflados. Parenquima pulmonar no evaluable por artefacto de movimiento. En estas condiciones se aprecia area de condensación-atelectasia en el segmento basal posterior y lateral derecho, asociado a moderado derrame pleural. Leve derrame pleural a izquierda. Esqueleto torácico sin lesiones. Pequeña hernia hiatal por deslizamiento. Lesión focal hepática hipodensa que mide 20 mm de diámetro mayor.
Impresión diagnóstica: Examen sin evidencias de tromboembolismo pulmonar. Foco de condensación-atelectasia basal derecho. Derrame pleural bilateral, mayor a derecha. Aumento del tamaño cardiaco, asociado a signos de insuficiencia tricuspidea. Pequeña hernia hiatal por deslizamiento. Lesión focal hepática hipodensa, se sugiere evaluar en forma dirigida.